TC de tórax
Hallazgos: Árbol traqueo-bronquial principal permeable. No se observan imágenes de condensación. Se observan dos nódulos subpleurales de 4 y 5 mm en el lóbulo superior derecho (imágenes 50 y 69). Nódulo de 3 mm en el segmento posterior del lóbulo superior derecho (imagen 87) Superficies pleurales y pericardio sin alteraciones. Corazón de tamaño normal. Grandes vasos mediastínicos de trayecto y calibre normales. No se observan linfonodos mediastínicos aumentados de tamaño. Esqueleto torácico sin lesiones traumáticas ni infiltrativas evidentes.
Impresión diagnóstica: Nódulos pulmonares, inespecíficos.